Descripción de hallazgos:
Tráquea y grandes bronquios permeables de calibre normal. Parénquima pulmonar bien insuflado. No observo área de consolidación ni signos de enfermedad pulmonar intersticial. Fina banda atelectasia en la base izquierda. Corazón y grandes vasos del mediastino de calibre y trayecto normal, no hay adenopatías mediastínicas. Pleural y pericardio sin alteraciones. En la estructura ósea del tórax no observo lesiones destructivas.

Impresión:
Sin hallazgos de significado patológico.